Informe de TC de tórax

Hallazgos:
Vía aérea principal permeable, con calcificaciones parietales bronquiales. Pequeño estrechamiento del lumen traqueal, que puede corresponder a secreciones y menos probablemente a engrosamiento parietal, se sugiere controlar. No identifico focos de condensación ni nódulos sospechosos. Opacidades en vidrio esmerilado en el segmento língular, que se extienden desde la región perihiliar hasta la subpleural. Se identifica la extenso retículo periférico de predominio en lóbulo medio, língula y lóbulos inferiores, asociado a algunas bronquiectasias por tracción en área focal de panalización en receso costofrénico lateral derecho. No se identifican derrame pleural ni neumotórax. Dilatación de la aurícula izquierda, calcificación en el velo anterior de la válvula mitral. Resto del corazón tamaño normal. Grandes vasos mediastínicos son de calibre normal. Ateromatosis aórtica y vasos supraaórticos. No se identifican adenopatías mediastínicas. Tiroides levemente aumentada de tamaño con nódulos calcificados en su interior. Cambio degenerativos dorsolumbares. No se identifican lesiones óseas de aspecto agresivo en el esqueleto torácico.

Impresión diagnóstica:
Opacidades en vidrio esmerilado del segmento lingular sugerentes de ocupación alveolar, de origen indeterminado. Considerar causa infecciosa inespecífica en el diagnóstico diferencial, controlar. Enfermedad pulmonar intersticial fibrosante, compatible con UIP. Dilatación auricular izquierda y calcificación del velo mitral anterior. Ateromatosis aórtica y vasos paraaórticos. Pequeño estrechamiento del lumen traqueal, que puede corresponder a secreciones y menos probablemente a engrosamiento parietal, se sugiere controlar. Bocio tiroideo con algunos nódulos calcificados en su interior